Descripción de hallazgos: Extenso derrame pleural derecho asociado a atelectasia completa del lóbulo inferior y lóbulo medio ipsilateral, con múltiples nódulos pulmonares bilaterales, los de mayor tamaño a derecha de hasta 11 mm y a izquierda de hasta 14 mm. Corazón de tamaño normal. Moderado derrame pericárdico. Aorta torácica, arteria pulmonar y vasos supraaórticos permeables y de calibres conservados. Múltiples adenopatías en hueco supraclavicular derecho de hasta 21 mm, en región axilar bilateral de hasta 17 mm. No se identifican linfoadenopatías mediastínicas. Existe una masa heterogénea irregular de 51 mm, en mama derecha, que se extiende hasta la piel. Se identifica además una masa de 43 mm ubicada en el espacio parotídeo cervical izquierdo. IMPRESIO DIAGNOSTICA: Múltiples nódulos pulmonares bilaterales con características de corresponder a implantes secundarios, asociados a extenso derrame pleural derecho con atelectasia completa del lóbulo inferior y medio ipsilateral. Adenopatías supraclaviculares derechas y axilares bilaterales. Derrame pericárdico. Masa de aspecto neoplásico en espacio parotídeo izquierdo. Masa mamaria derecha de aspecto neoplásico.